Informe de TC de tórax
Hallazgos: Vía aérea principal permeable. Engrosamiento difuso de las paredes bronquiales. Severo enfisema pulmonar paraseptal y centrolobulillar. No se observa focos de condensación. Opacidad nodular pleuropulmonar apical derecha retráctil, de 24 mm en su eje mayor. No se observa derrame pleural. Calcificación pequeña basal pulmonar izquierda, benigna. Grandes vasos mediastínicos de calibre normal, con calcificaciones parietales aórticas y en troncos supraaórticos. Corazón de tamaño normal. Calcificaciones coronarias. No se observa derrame pericárdico. No se observa adenopatías mediastínicas. Acentuados cambios degenerativos en columna vertebral, con acuñamiento del octavo cuerpo vertebral.
Impresión: Severo enfisema pulmonar. Opacidad pleuropulmonar apical derecha, de naturaleza indeterminada. Ateromatosis aortocoronaria y de troncos supraaórticos. Acuñamiento vertebral dorsal medio.